TC de tórax
Descripción de hallazgos: Vía aérea principal permeable, secreciones persistentes no oclusivas en bronquio fuente derecho. Leve neumotórax bilateral. Se han resuelto las condensaciones periféricas del lóbulo inferior izquierdo y han disminuido de tamaño las del lóbulo inferior derecho. El enfisema pulmonar y los cambios fibróticos conocidos no han variado. Aumento del neumomediastino. No se observa derrame pleural. El resto del examen sin nuevos hallazgos relevantes que consignar.